Hallazgos:
Árbol traqueo-bronquial principal permeable. Pulmones sin imágenes de condensación. En el segmento superior del lóbulo inferior derecho se identifica un nódulo sólido, con bordes bien definidos, mide 9 mm (imagen 183, 9.6 x 8.3 mm), con volumen de 0.4 mL. Otro nódulo calcificado, mide 3 mm (imagen 180), benigno. Superficies pleurales y pericardio sin alteraciones. Corazón de tamaño normal. Grandes vasos mediastínicos de trayecto y calibre normales. No se observa linfonodos mediastínicos ni hiliares aumentados de tamaño. Esqueleto torácico sin lesiones óseas traumáticas ni destructivas.

Impresión:
Nódulo sólido del lóbulo inferior derecho, de naturaleza indeterminada.